Tomografía computada de tórax
Hallazgos: Árbol tráqueo-bronquial principal permeable. Algunas bronquiectasias basales bilaterales. Grandes vasos mediastínicos de trayecto y calibre normal. Tronco de arteria pulmonar mide 24mm. Aorta ascendente mide 33 mm y su porción descendente mide 28 mm. de diámetro. Calcificaciones parietales aórticas marginales. Pulmones moderadamente insuflados, con pequeñas bandas atelectásicas subsegmentarias en ambos lóbulos inferiores. Nódulo de 4mm. en segmento ápico-posterior de LSI.. No se observa derrame pleural. No se observa linfonodos mediastínicos aumentados de tamaño. Corazón de tamaño normal. En cortes superiores de abdomen se observan dos lesiones focales hepáticas, hipodensas, bien definidas de aspecto quístico.
Impresión: Ateromatosis aórtica. Pequeñas bandas atelectásicas basales bilaterales. Leve dilatación bronquial en los lóbulos inferiores.